TC de tórax
Hallazgos: Árbol tráqueo bronquial principal permeable. Pequeño nódulo subpleural en el lóbulo medio sin variación. Enfisema pulmonar moderado asociado a fibrosis cortical en lóbulos inferiores, sin variaciones significativas. Grandes vasos mediastínicos de calibre normal, con ateromatosis significativa de la aorta descendente. No se observa linfonodos mediastínicos aumentados de tamaño. Corazón de tamaño normal. Lipoma intramuscular del músculo redondo mayor derecho, sin variaciones significativas respecto a estudios previos.
Impresión: Control de ca de Colon, sin variaciones significativas respecto a control previo.